TC de tórax

Hallazgos:
Examen limitado por artefacto de movimiento. No se observan defectos de llene sugerentes de trombos en sistema arterial pulmonar. Arteria pulmonar a nivel de la bifurcación de calibre aumentado, mide 30 mm. Cardiomegalia global. No se observa desviación de septo. Relación VD/VI menor a 1. Pequeño defecto de llene en vena cava superior que se extiende a aurícula derecha. Aorta torácica de calibre y trayecto normal. Árbol tráqueo-bronquial principal permeable. Algunas opacidades con atenuación en vidrio esmerilado de predominio periférico. Leve derrame pleural bilateral, mayor a derecha, con atelectasia de segmentos adyacentes. Linfonodos mediastínicos aumentado de tamaño en ubicación paratraqueal inferior Catéter venoso con extremo distal en vena cava superior. Sonda enteral con extremo distal avanzado a abdomen. Reflujo de contraste de vena cava inferior a vena suprahepáticas. Incidentalmente se observan hepatomegalia, con hígado marcadamente nodular

Impresión:
Examen sin evidencia de tromboembolismo pulmonar hasta ramas segmentarias. Pequeño defecto de llene en vena cava superior y aurícula derecha, compatible con trombo. Opacidades en vidrio esmerilado que pueden estar en el contexto de cuadro inflamatorio - infeccioso. Linfonodos mediastínicos aumentado de tamaño, inespecíficos. Incidentalmente hepatomegalia y signos de daño hepático crónico.